TC DE TÓRAX

DESCRIPCIÓN DE HALLAZGOS:
Aorta torácica permeable y de calibre conservado, sin imágenes parietales espontáneamente hiperdensas ni flap de disección. Placas de ateroma parcialmente calcificadas parietales aórticas. Troncos arteriales supraorticos permeables. Emergencia de tronco celíaco, arteria mesentérica superior y arterias renales permeables. Tronco de la arteria pulmonar de calibre normal, sin defectos de llene que sugieran tromboembolismo pulmonar central ni segmentario. Las venas subclavia proximal y tronco venoso braquiocefálico a izquierda se encuentran atresicos y sin flujo, compatible con trombosis antigua. La vena yugular interna izquierda presenta un defecto de llene central compatible con trombo reciente. Circulacion venosa colateral a izquierda. Catéter de reservorio en pared torácica anterior izquierda con catéter con extremo en tronco venoso braquiocefálico izquierdo, en un trayecto en que dicho vaso no presenta lumen permeable, hay burbujas de gas asociado a aumento de la densidad de aspecto inflamatorio del tejido adiposo circundante. Vena yugular interna , tronco venoso y vena subclavia derecha permeables. Corazón de tamaño normal. Linfonodos paraaórticos derechos de hasta 7 mm. Vía aérea principal permeable. No se observa imágenes de condensación. Nódulos pulmonares bilaterales múltiples de entre 2 y 9 mm. No se observa derrame pleural ni neumotórax. Fenómenos atelectásicos en los lóbulos inferiores.

IMPRESIÓN DIAGNÓSTICA:
Signos de trombosis reciente de vena yugular interna izquierda. Trombosis antigua con ausencia de lumen permeable del tronco venoso izquierdo, cateter de quimioterapia con su extremo a nivel de segmento vascular sin flujo, presentando un foco de mediastinitis localizada en torno a el. Ateromatosis cálcica aórtica. Nódulos pulmonares bilaterales sugerentes de implantes secundarios.